Hallazgos: Árbol tráqueo-bronquial principal permeable. Grandes vasos mediastínicos de trayecto y calibre normal. Placas de ateroma aórticas, troncos supraaórticos y arterias coronarias. Pulmones bien insuflados, sin imágenes de condensación ni nódulos mayores de 3 mm. Leve enfisema pulmonar centrilobulillar y paraseptal de predominio en lóbulos superiores. No se observa derrame pleural. No se observan linfonodos mediastínicos aumentados de tamaño. Corazón de tamaño normal.
Impresión: Ateromatosis aórtica, de troncos supraaórticos y de arterias coronarias. Leve enfisema pulmonar.